Tomografía computada de tórax
Hallazgos: Árbol tráqueo-bronquial principal permeable. Aorta torácica prominente, la aorta ascendente mide 40 mm y la descendente 31 mm, con calcificaciones parietales. Calcificación de válvula aortica. Bandas atelectásicas bibasales, opacidad de relleno alveolar peribroncovascular basal posterior izquierda. Pequeños nódulos pulmonares calcificados menores de 4 mm en segmento superior del LID. No se observa derrame pleural. No se observa linfonodos mediastínicos aumentados de tamaño. Corazón marcadamente aumentado de tamaño.
Impresión: Condensación atelectásica basal izquierda. Nódulos calcificados pulmonares compatibles con granulomas. Cardiomegalia.